Hallazgos:
Vía aérea principal permeable. No se observan focos de condensación ni nódulos mayores de 4 mm. Algunas imágenes aisladas de enfisema centro-lobulillar. No se observa derrame pleural. Grandes vasos mediastínicos de calibre conservado, con algunas placas de ateroma calcificadas parietales aórticas y de tronco supraaórticos. Corazón de tamaño normal. Calcificaciones en arterias coronarias. Linfonodos mediastínicos de tamaño normal. Nódulo cervical inferior derecho, de 15 mm, sin variaciones respecto a estudio previo.

Impresión diagnóstica:
Nódulo cervical inferior derecho estable en tamaño. Ateromatosis cálcica aórtica, de tronco supraaórticos y de arterias coronarias.